INFORME DE TC DE TÓRAX
DESCRIPCIÓN DE HALLAZGOS: Examen limitado por artefacto de movimiento respiratorio y adquisición en espiración. Vía aérea principal permeable. Atelectasia parcial de los lóbulos inferiores y segmentaria del lóbulo medio. No se observa focos de condensación. Derrame pleural leve izquierdo. Grandes vasos mediastínicos permeables y de calibre normal. Reservorio de quimioterapia en pared torácica anterior derecha, con extremo de catéter en aurícula derecha. Catéter central derecho periférico con extremo también en aurícula derecha. Corazón de tamaño normal, leve derrame pericárdico. No se observaron adenopatías. Sonda enteral avanzada a estómago. Sin lesiones óseas de carácter agresivo.
IMPRESIÓN: Leve derrame pleural izquierdo y leve derrame pericárdico. Atelectasias bilaterales.